TC de tórax

Descripción de hallazgos:
Aorta torácica marcadamente elongada, tortuosa y con placas de ateromas de superficie irregular en el arco. Arteria pulmonar de calibre normal, permeable. No observo adenopatías mediastínicas. Tráquea y bronquios principales permeables. Persisten múltiples nódulos y masas pulmonares bilaterales, los que han aumentado de tamaño, a modo de ejemplo un nódulo en la región central del lóbulo inferior izquierdo, mide 19 mm (antes 10 mm). Nódulo en lóbulo superior derecho, mide 17 mm (antes 13 mm. Nódulo en el segmento lateral del lóbulo medio mide 10 mm (antes 6 mm). Nódulo basal lateral, lóbulo inferior derecho, mide 27 mm (antes 10 mm). No observo derrame pleural ni pericárdico. Discreta elevación del hemidiafragma derecho. Calcificaciones de arterias coronarias.

Impresión:
Progresión de enfermedad neoplásica diseminada caracterizado por aumento de tamaño de nódulos pulmonares, correspondientes a implantes. Acentuada ateromatosis aoto coronaria.